TC de tórax

Descripción de hallazgos:
Árbol traqueobronquial principal permeable. No se observan focos de condensación ni nódulos sospechosos. Granuloma calcificado en el LID. Blandas atelectásicas bibasales, sin variación. Mínimo derrame pleural derecho. Grandes vasos mediastínicos de calibre conservado. Ateromatosis aortocoronaria y vasos supraaórticos sin cambios. Corazón de tamaño normal. No se observan linfonodos mediastínicos aumentados de tamaño. No se identifican lesiones óseas de aspecto agresivo.

Impresión:
Estudio sin evidencia de diseminación torácica de primario conocido. Mínimo derrame pleural derecho.